Informe de TC de tórax
Descripción de hallazgos: Corazón y vasos mediastínicos de calibre y trayecto normal. No observo adenopatías mediastínicas. La tráquea y los grandes bronquios son permeables, no hay lesiones luminales. No hay bronquiectasias. Parénquima pulmonar de volumen y arquitectura normal, sin zonas de condensación. No se demostró nódulos pulmonares sospechosos de implantes secundarios. Nódulo en vidrio esmerilado puro de 5 mm en el lóbulo superior izquierdo (imagen 94). Superficies pleurales, pericardio sin alteraciones. No hay lesiones óseas de tipo destructivas.
Impresión: Sin evidencia de diseminación torácica de primario conocido. Pequeño nódulo pulmonar sub sólido, se sugiere controlar.